TC DE TÓRAX
HALLAZGOS: Similar extensión torácica del rasgo de disección aórtico conocido, con inicio inmediatamente distal al origen de la arteria subclavia izquierday que se extiende hacia la aorta abdominal. El lumen verdadero se observa permeable en toda su extensión torácica, con moderada compresión en segmento proximal. El lumen falso también se observa permeable en la mayoría de su extensión abdominal, excepto hacia su aspecto más proximal donde muestra trombosis inicial. Arterias intercostales hasta T6 nacen tanto del lumen falso como del verdadero y las intercostales a nivel de T7 hacia caudal nacen desde el lumen falso. El diámetro máximo segmento comprometido alcanza los 36 mm y no ha variado respecto a estudio previo. Tejidos periaórticos sin cambios. Raíz y aorta ascendente de calibre normal. Normal origen de los vasos coronarios. Troncos supraaórticos de origen convencional, no comprometidos por el rasgo de disección. Se agregado leve derrame pleural bilateral, mayor a izquierda. Pericardio fino, sin derrame. Corazón de tamaño normal. Tronco de la arteria pulmonar sin cambios. Árbol bronquial principal permeable. Se ha agregado un pequeño foco en vidrio esmerilado en el segmento apical de lóbulo superior derecho. Nódulo de 12 mm adherido a la cisura mayor, sin cambios. Atelectasias subsegmentarias bibasales. Linfonodos mediastínicos de tamaño normal. Esqueleto torácico sin lesiones agresivas. Resto del estudio sin cambios.
IMPRESIÓN: Control de disección de aórtica Stanford B, de similar extensión y diámetro del segmento comprometido en el tórax. Se ha agregado leve derrame pleural bilateral, como factor de riesgo de complicación. Han aparecido un pequeño foco en vidrio esmerilado en segmento apical del lóbulo superior derecho, inespecífico.